Descripción de hallazgos: Árbol traqueo-bronquial principal permeable. En este estudio no dirigido se observa un defecto de llene en la rama de la arteria pulmonar para el lóbulo inferior derecho y que se extiende hacia los segmentos basales. Se asocia a imagen de condensación en los segmentos comprometidos, de centro radiolúcido y con ausencia de realce tras el uso de contraste. Moderado derrame pleural derecho, de densidad líquida, sin signos de organización ni áreas de engrosamiento pleural nodular. No se observa derrame pleural a izquierda. Atelectasias subsegmentarias en del pulmón derecho. No se observan nódulos pulmonares sospechosos. Imagen quística aislada de 10 mm en el lóbulo superior derecho. Pericardio fino. Grandes vasos mediastínicos de calibre y trayecto conservados. Tronco de la arteria pulmonar de 27 mm. Corazón de tamaño normal, con relación VD/ VI menor de 1. No se observan linfonodos mediastínicos mayores de 10 mm. Glándula tiroides aumentada de tamaño en forma difusa. Esqueleto torácico sin lesiones de aspecto infiltrativo evidentes. Secuelas de fracturas de los arcos costales anteriores entre la 2ª y 8ª costilla. Barras y tornillos metálicos de estabilización en columna tóraco-lumbar. Pequeño nódulo de 9 mm en el plano dermo-epidérmico de la pared torácica anterior derecha, inespecífico. Pequeños nódulos mamarios bilaterales de hasta 9 mm, con uno parcialmente calcificado en la mama derecha. Catéter venoso epicutáneo derecho, con extremo distal en vena cava superior.
Impresión: Tromboembolismo pulmonar de la rama de la arteria pulmonar para el lóbulo inferior y de segmentos basales derechos, sin signos de sobrecarga ventricular derecha, con foco de condensación sugerente de infarto pulmonar. Moderado derrame pleural derecho. Bocio. Fracturas costales derechas antiguas. Pequeños nódulos mamarios.